Informe de TC de tórax

Descripción de hallazgos:
Adecuado contraste de la arteria pulmonar y sus ramas principales. No se observa defectos de llene sugerentes de trombos en el árbol arterial pulmonar. Tronco arterial pulmonar de calibre normal. Cámaras cardíacas de tamaño normal, con adecuada relación entre ellas. No se observa derrame pericárdico. Calcificaciones coronarias. Aorta torácica de calibre conservado. No se identifica adenopatías mediastínicas. No se observa derrame pleural. Vía aérea principal permeable, con algunas secreciones. Engrosamiento de paredes bronquiales. Bronquiectasia cilíndrica aislada en el segmento apical del lóbulo superior derecho. Algunas bandas de aspecto residual en los lóbulos superiores. Pequeño nódulo de 4 mm en el segmento lateral del lóbulo medio (imagen 210). Nódulo en vidrio esmerilado de 9 mm en el mismo segmento (imagen 197). Algunas densidades centrolobulillares en el lóbulo inferior derecho. No se observa focos de condensación. Esqueleto torácico sin lesiones infiltrativas. Diástasis de los músculos rectos abdominales.

Impresión diagnóstica:
Sin evidencias de tromboembolismo pulmonar. Nódulo en vidrio esmerilado del lóbulo medio, que se sugiere controlar en 3 - 6 meses. Pequeño nódulo del lóbulo medio de naturaleza indeterminada.